TC DE TÓRAX

HALLAZGOS:
Vía aérea principal permeable. Extenso enfisema paraseptal y centrolobulillar bilateral, con algunas bulas en los lóbulos superiores, la mayor de 58 mm en el vértice derecho. Pequeñas áreas de relleno alveolar en la periferia del lóbulo inferior derecho. Atelectasias subsegmentarias en lóbulos inferiores. No se observa derrame pleural ni neumotórax. Grandes vasos mediastínicos de calibre conservado, con placas de ateromas parietales calcificadas aórticas. Corazón de tamaño conservado. Calcificaciones en arterias coronarias. Linfonodos mediastínicos de tamaño normal. Tiroides aumentada de tamaño, con algunas imágenes nodulares hipodensas, bilaterales, la mayor de 28 mm a izquierda. Hernias diafragmáticas posteriores con contenido adiposo, de mayor tamaño a derecha. Acuñamiento de cuerpo vertebral T7 y marcados cambios degenerativos de la columna dorsal, con incurvación escoliótica de convexidad izquierda.

IMPRESIÓN DIAGNÓSTICA:
Enfisema pulmonar buloso. Pequeñas áreas de relleno alveolar en lóbulo inferior derecho. Ateromatosis cálcica aórtica y de arterias coronarias. Bocio nodular. Aplastamiento vertebral T7.